HALLAZGOS:
Árbol tráqueo-bronquial principal permeable. Grandes vasos mediastínicos de trayecto y calibre normal. La arteria aorta ascendente mide 34 mm, la porción descendente mide 25 mm. El tronco de la arteria pulmonar mide 24 mm. Todos los parámetros anteriores dentro de límites normales. Pulmones bien insuflados, sin sombras de condensación. En el segmento anterior del lóbulo superior derecho se observa un nódulo de 4 mm. No se observa derrame pleural. No se observa linfonodos mediastínicos aumentados de tamaño. Ateromatosis cálcica de aorta descendente. Corazón de tamaño normal. El examen en ventana ósea muestra cambios degenerativos multisegmentarios, sin evidencias de lesiones líticas ni blásticas.

IMPRESIÓN DIAGNÓSTICA:
Examen sin evidencias de diseminación de enfermedad de base. Pequeño nódulo indeterminado en segmento anterior del lóbulo superior derecho. Se sugiere controlar.